INFORME DE TC DE TÓRAX
HALLAZGOS: Árbol traqueo-bronquial principal permeable. En la periferia del segmento basal anterior y lateral del LID, se identifica una masa periférica de aproximadamente 5,3 cm de diámetro, con un área de condensación y atenuación en vidrio esmerilado en el parénquima adyacente. Presenta zonas de densidad líquida en su interior. No presenta cambios significativos con respecto a examen previo. Contacta ampliamente la superficie pleural, sin signos categóricos de invasión de la pared. Nódulo de 6 mm en el segmento superior del LID, presente en estudio previo. Linfonodo subcarinal discretamente aumentado de tamaño (15 mm en el eje menor). Corazón de tamaño conservado. Pleura y pericardio sin alteraciones. Grandes vasos mediastínicos, de trayecto conservado. Elongación del arco Aórtico. Tronco de la arteria pulmonar mide 27 mm, la raíz de la Aorta ascendente mide 31 mm. No se identifican lesiones óseas destructivas en el siguiente estudio.
IMPRESIÓN: Masa del lóbulo inferior derecho con áreas de condensación y vidrio esmerilado adyacentes. El diagnóstico diferencial incluye neoplasia vs. infección. Adenopatía subcarinal. Nódulo pulmonar basal derecho.